TC de tórax
Hallazgos: Tráquea y bronquios permeables, de calibre conservado. En ambos lados se observan algunos focos de aumento de densidad en vidrio esmerilado, de distribución parcheada, con algunas imágenes de relleno alveolar, en particular, una ubicada en el segmento medial del lóbulo medio, con una cavitación en su interior. Esta última de 13 mm. Derrame pleural bilateral, leve mayor a izquierda. Grandes vasos de trayecto y calibre conservado. Placas de ateroma calcificadas en la pared aórtica. Corazón de tamaño normal. Leve cantidad de líquido pericárdico. Linfonodos hiliares y mediastínicos de tamaño normal. Sonda enteral avanzada al abdomen. Vía venosa con extremo en vena cava superior.
Impresión: Derrame pleural bilateral mayor a izquierda. Focos de vidrio esmerilado y relleno alveolar, uno de ellos cavitado en el lóbulo medio, concordante con un compromiso infeccioso.